TC de tórax

Hallazgos:
Examen limitado por acentuado artefacto por movimiento respiratorio. Vía aérea principal permeable. Derrame pleural bilateral moderado, sin signos de complicación, asociado atelectasia parcial de los lóbulos inferiores. Nódulo sólido pulmonar izquierdo adyacente a la cisura mayor de 14 mm (imagen 93). Nódulo sólido en la língula de 9 mm (imagen 133). Nódulo sólido de 11 mm en el segmento apical del lóbulo superior derecho (imagen 56). Han disminuido los signos de edema intersticial. Grandes vasos mediastínicos permeables y calibre conservado, con placas de ateroma calcificadas parietales aórticas y en troncos supraaórticos, estos últimos se encuentran elongados. Corazón aumentado de tamaño, a expensas de las aurículas. Calcificación del anillo mitral. Linfonodos paracardíacos derechos de hasta 9 mm. Esqueleto torácico sin lesiones infiltrativas. Disminución de altura de algunos cuerpos vertebrales dorsales medios. Acentuados cambios degenerativos glenohumerales. Sonda enteral avanzada a estómago.

Impresión diagnóstica:
Derrame pleural bilateral moderado. Nódulos pulmonares izquierdos de naturaleza indeterminada. Adenopatías paracardíacas derechas. Ateromatosis aórtica.